DESCRIPCIÓN DE HALLAZGOS: Tráquea y bronquios fuentes permeables. Nódulo en el segmento superior del lóbulo inferior derecho completamente calcificado, mide 15 mm (135), de contorno lobulado, impresiona endobronquial. Nódulo en vidrio esmerilado de 5 mm el segmento basal lateral del lóbulo inferior izquierdo (163). Atelectasia del lóbulo medio asociada a bronquiectasias varicosas, sin obstrucción endobronquial proximal. Linfonodos hiliares derechos calcificados. No se observa linfonodos mediastínicos mayores de 10 mm. Corazón de tamaño aumentado por dilatación leve de las cámaras derechas. Aorta de trayecto y calibre normal. Tronco de la arteria pulmonar de calibre conservado, mide 23 mm. No se observa derrame pericárdico ni pleural. Esqueleto torácico sin lesiones óseas destructivas. Lesión redondeada, bien definida, hipodensa en lóbulo hepático izquierdo, que mide 12 mm, de aspectono agresivo. Nódulo en el istmo tiroideo hipodenso, de 7 mm.
IMPRESIÓN: Atelectasia crónica del lóbulo medio. Leve dilatación de cámaras cardíacas derechas.